Hallazgos: Examen técnicamente inadecuado para estudio de tromboembolismo. En estas condiciones no se identifican defectos de llene evidentes en arteria pulmonar hasta ramas segmentarias. Árbol traqueo-bronquial principal permeable. No se identifican nódulos pulmonares de aspecto sospechoso ni focos de condensación. Atelectasia parcial de ambos lóbulos inferiores, de mayor a izquierda Leve a moderado derrame pleural izquierdo, loculado. Leve derrame pleural derecho. Pericardio sin alteraciones. Corazón de tamaño normal. Grandes vasos mediastínicos de trayecto y calibre normales. Ateromatosis calcificada aórtica y arterias coronarias Adenopatías subcarinales de hasta 13 mm. Aumento de tamaño difuso de la glándula tiroides, sin lesiones evidentes por este método Lesión esclerótica de 8 mm la porción anterior del cuerpo vertebral de D12 bien delimitada, de aspecto no agresivo.
Impresión diagnóstica: Moderado derrame pleural izquierdo, loculado. Leve derrame pleural derecho. Adenopatías subcarinales. Ateromatosis calcificada aórtica y de arterias coronarias. Bocio difuso. Se sugiere complementar hallazgo con ecografía. Lesión esclerótica de aspecto no agresivo en el cuerpo vertebral de D12